Informe de TC de tórax

Hallazgos:
Vía aérea principal permeable. No se observa focos de condensación ni nódulos pulmonares, tampoco derrame pleural. Grandes vasos mediastínicos permeables y de calibre conservado. Algunas placas de ateroma parietales aórticas. Corazón tamaño normal. No se observa derrame pericárdico. Reservorio subcutáneo pectoral izquierdo, con extremo de catéter en vena cava superior. Linfonodos normales. No se observa lesiones óseas de carácter agresivo.

Impresión:
Sin evidencia diseminación secundaria.